INFORME DE TC DE TÓRAX

HALLAZGOS:
Árbol traqueo bronquial principal permeable. Parénquima pulmonar de estructura normal sin focos de condensación ni nódulos pulmonares. No se observa derrame pleural. Superficies pleurales sin alteraciones. Grandes vasos mediastínicos sin alteraciones. Corazón de tamaño normal. Pericardio sin alteraciones. Linfonodos mediastínicos de tamaño normal. Esqueleto toráxico sin lesiones.

IMPRESIÓN:
Examen sin hallazgos de significado patológico.